TC de tórax
Hallazgos: Tráquea y bronquios principales permeables. Cisura accesoria en el lóbulo superior izquierdo. En contacto con ésta se observa una masa lingular bien delimitada que determina incurvación de las estructuras broncovasculares adyacentes. Pequeño foco de relleno alveolar en el segmento medial del lóbulo medio y algunas aéreas de atenuación parenquimatosa en vidrio esmerilado en lóbulos superiores y lóbulo inferior derecho, con finas bandas parenquimatosas, en relación a focos de condensación vistos en radiografías previas. No se observan nódulos sospechosos. Atelectasia pasiva del segmento basal posterior del lóbulo inferior derecho. Leve derrame pleural derecho y laminar a izquierda. Corazón de tamaño normal. Superficie pericárdica sin alteraciones. La vena yugular interna derecha está disminuida de calibre, presenta contenido lineal hipodenso en el lumen, posiblemente trombosis no reciente.. Grandes vasos mediastínicos de trayecto y calibre conservados. No se observan adenopatías mediastínicas. No se observan lesiones óseas destructivas en el esqueleto torácico.
Impresión diagnóstica: Hallazgos compatibles con atelectasia redonda del lóbulo superior izquierdo. Pequeño foco de relleno alveolar del lóbulo medio y focos bilaterales de vidrio esmerilado, posiblemente en contexto de neumonía en resolución. Derrame pleural bilateral, mayor a derecha.